INFORME DE TC DE TÓRAX
DESCRIPCIÓN DE HALLAZGOS: Árbol traqueo bronquial principal permeable. Pulmones adecuadamente insuflados. No se identifican focos de condensación. Nódulo poligonal subpleural de 4 mm en el segmento anterior del lóbulo superior izquierdo (imagen 43). Nódulo subpleural de 7 mm en la cisura menor (imagen 81). Superficies pleurales sin alteraciones. Corazón de tamaño normal. Pericardio sin alteraciones. Grandes vasos mediastínicos de trayecto y calibre conservado. Placas de ateroma calcificadas aórticas y coronarias. Placa no calcificada de superficie irregular en aorta descendente. No se identifican linfonodos mediastínicos aumentados de tamaño. Cambios degenerativos multisegmentarios en esqueleto torácico.
IMPRESIÓN: Nódulos pulmonares con aspecto sugerente de linfonodos. Ateromatosis aortocoronaria.